Tomografía computada de tórax

Antecedentes clínicos:
Compromiso de conciencia. Infección respiratoria. Marcapaso.

Hallazgos:
Tráquea y bronquios permeables. Escasas secreciones traqueales. Menor calibre de bronquios principales y bronquios lobares . Hipoinsuflación. Derrame pleural bilateral, leve a moderado, simétrico, con densidad en rango líquido. Atelectasias bibasales en relación al derrame. Engrosamiento intersticial periférico con líneas septales y vidrio esmerilado perihiliar bilateral No se identifican otras áreas de condensación. Importante aumento del tamaño cardíaco a expensas de todas las cavidades, de predominio auricular, mayor en aurícula derecha. Calcificaciones en válvula aórtica, en anillo mitral y en arterias coronarias. Arteria pulmonar levemente dilatada de 31 mm. Aorta elongada, con placas de ateroma calcificadas en el cayado. Elongación de tronco vasculares supraaórticos. Sonda marcapaso subclavio izquierdo con extremo distal en ápex ventricular derecho. Vena cava superior de mayor calibre probablemente determinado por fenómenos congestivos. Leve derrame pericárdico. No se identifican adenopatías mediastínicas ni hiliares. Desplazamiento esofágico hacia lateral izquierdo por crecimiento auricular izquierdo previamente descrito. Para del tórax conservado. Cambios degenerativos de la columna dorsal. Fractura por insuficiencia acuñamiento anterior de T12. No hay compromiso muro posterior. Luxación anterior de cabeza humeral derecha. Colelitiasis como hallazgo incidental.

Impresión:
Moderado derrame pleural bilateral. Signos de edema intersticial. Importante cardiomegalia. Calcificaciónes mitroaórtica y en arterias coronarias. Leve derrame pericárdico. Mayor calibre de la arteria pulmonar, probablemente determinado por fenómenos de hipertensión pulmonar.